Informe de TC de tórax

Descripción de hallazgos:
Árbol traqueo bronquial principal permeable. No se observan focos de condensación. El nódulo sólido espiculado del lóbulo superior izquierdo no presenta cambios significativos respecto a examen previo, mide 38 mm. La masa peribroncovascular del lóbulo superior derecho tampoco presenta cambios significativos, mide 17 mm. Los nódulos subpleurales bilaterales sin variaciones significativas en tamaño o en densidad respecto a examen previo. No hay derrames pleural ni pericárdico. Grandes vasos mediastínicos de calibre habitual. El tronco de la arteria pulmonar mide 24 mm, la aorta ascendente mide 28 mm y la aorta descendente mide 24 mm. Corazón de tamaño normal. No se observan linfonodos mediastínicos aumentados de tamaño. Las lesiones escleróticas de la columna vertebral, esternón y costales no presentan cambios significativos.

Impresión:
Nódulo izquierdo y masa pulmonar derecha, sin cambios significativos respecto a examen previo. Pequeños nódulos subpleurales bilaterales sin cambios significativos. Lesiones óseas escleróticas sin cambios. /addendum 1-Oct-14 Addendum creado por [NOMBRE] Addendum: La masa del LSD mide 38 mm y el nodulo del LSI mide 17 mm.